Informe de TC de tórax
Descripción de hallazgos: Traquea y bronquios principales permeables. Nódulo de 5 mm plano en el segmento lingular inferior. Nódulo subpleural de 4 mm, basal lateral del lóbulo inferior izquierdo. En el mediastino no se reconoce adenopatías. Corazón y vasos de calibre y trayecto normal. No hay derrame pleural ni pericárdico. No se reconocen lesiones óseas.
Impresión diagnóstica: Pequeños nódulos pulmonares de aspecto indeterminado.